Tomografía computada de tórax

Descripción de hallazgos:
Tráquea y bronquios principales de calibre normal, permeables­, con engrosamiento parietal difuso. Se ha resuelto casi completamente el derrame pleural izquierdo loculado, persistiendo leve engrosamiento y derrame pleural de ese lado. No han aparecido nódulos sospechosos. No se observa focos de condensación. Atelectasia parcial del lóbulo inferior izquierdo. Moderado enfisema centrolobulillar y leve enfisema paraseptal, sin cambios. Corazón de tamaño normal. Pericardio sin alteraciones Grandes vasos mediastínicos permeables y de calibre conservado. Han disminuido discretamente de tamaño las adenopatías en el hilio pulmonar izquierdo y paraesofágica izquierda, actualmente miden hasta 9 mm. Esqueleto torácico sin lesiones agresivas evidentes.

Impresión:
Resolución casi completa del derrame pleural izquierdo. Menor tamaño de las adenopatías hiliares y mediastínicas. Moderado enfisema pulmonar.